TOMOGRAFÍA COMPUTADA DE TÓRAX

HALLAZGOS:
Árbol tráqueo-bronquial principal permeable. Grandes vasos mediastínicos de trayecto y calibre normal. Placas de ateromatosis calcificadas en el arco aórtico. En ambos campos pulmonares distribuidos difusamente se observan múltiples nódulos pulmonares. Nódulo lingular que medía 2,65 mide 3,55 cm. Nódulo del lóbulo medio que medía 2,1 cm. mide 2,5. Nódulo del segmento basal medial de lóbulo inferior derecho que medía 2 cm, mide 2,8 cm. Nódulo del segmento superior del lóbulo inferior derecho que media 1,3 cm , mide 1,7 cm. Nódulo del segmento basal anterior del lóbulo inferior derecho que media 1,88 cm mide 2 cm. Han aumentado de tamaño también los nódulos restantes. Opacidades en vidrio esmerilado periférico subpleurales y engrosamientos reticulares intralobulillares sin variaciones con respecto a estudio previo. Leve derrame pleural izquierdo.. Adenopatías mediastínicas hilliares y mediastínicas de mayor tamaño que en estudio previo. Corazón de tamaño normal. Se han hecho evidente lesiones óseas en vértebras dorsales con focos predominantemente escleróticos. Catéter de quimioterapia en vena cava superior.

IMPRESIÓN DIAGNÓSTICA:
Control de cáncer de mama, que muestran aumento significativo en número y tamaño de lesiones pulmonares. Adenopatías hiliares y mediastínicas, de mayor tamaño que en estudio previo. Metástasis óseas Enfermedad intersticial difusa, sin variaciones